Informe de TC de tórax

Hallazgos:
Examen técnicamente adecuado, con buena opacificación de la arteria pulmonar y sus ramas. Se observan defectos de llene endovasculares en ramas para segmentos de basales de LID, segmentos de LM y de língula. Tronco de la arteria pulmonar de 23 mm de diámetro. Relación VD/VI menor 1. Ambos valores en rango normal. Grandes vasos mediastínicos sin alteraciones. Linfonodos mediastínicos de tamaño normal. Corazón de tamaño normal. Árbol traqueo-bronquial principal permeable. Pulmones adecuadamente insuflados, sin imágenes de condensación ni nódulos.

Impresión:
Tromboembolismo pulmonar segmentario bilateral, sin signos de sobrecarga ventricular derecha.